Hallazgos: Traquea y bronquios permeables, de calibre normal. Leve engrosamiento de paredes bronquiales. No se observan focos de condensación. Nódulo de 5 mm en el LII (imagen 253). Superficies pleurales normales, sin derrame. Aorta torácica y arteria pulmonar de calibre conservado. Corazón de tamaño normal. Linfonodos hiliares y mediastínicos de tamaño normal. No se identifican lesiones óseas.
Impresión: Pequeño nódulo pulmonar basal izquierdo inespecífico.